INFORME DE TC DE TÓRAX
HALLAZGOS: Árbol traqueo-bronquial principal permeable. Leve engrosamiento bronquial difuso. No se observan focos de condensación ni nódulos pulmonares de carácter sospechoso. Bandas parenquimatosas subpleurales bilaterales de predominio basal. Leve enfisema pulmonar paraseptal. Pequeña placas pleurales calcificadas bilaterales, en la superficie diafragmática. No se observa derrame pleural. Corazón de tamaño normal. Ateromatosis coronaria. Pericardio fino. Grandes vasos mediastínicos de trayecto y calibre normales. Ateromatosis de arco y aorta descendente. No se observan linfonodos mediastínicos aumentados de tamaño. Esqueleto torácico sin lesiones de aspecto infiltrativo. Pequeña hernia hiatal por deslizamiento. Imagen litiásica calicial de 5 mm en riñón derecho.
IMPRESIÓN: Hallazgos compatibles con enfermedad pleuropulmonar relacionada a asbesto. Ateromatosis aortocoronaria. Nefrolitiasis derecha no obstructiva.